Hallazgos:
Examen técnicamente adecuado, con buena opacificación de la arteria pulmonar y sus ramas. No se observa defectos de llene en el árbol arterial pulmonar compatibles con trombos. Tronco de la arteria pulmonar de 28 mm de diámetro. Cámaras cardiacas de tamaño conservado, con relación VD/VI < 1. Algunas placas de ateroma calcificadas en aorta. No se observa linfonodos mediastínicos aumentados de tamaño. No se observa derrame pleural. Aérea permeable. Abundante contenido hipodenso en bronquios fuentes y bronquios segmentarios y subsegmentarios de los lóbulos inferiores. No se observa focos de condensación ni nódulos sospechosos. Bandas atelectásicas bibasales. Esqueleto torácico sin lesiones destructivas. Sonda enteral con extremo distal en estómago. Pequeña hernia hiatal por deslizamiento. Nódulos hipodensos de aspecto quístico grandes renales bilaterales.

Impresión:
Examen sin evidencias de tromboembolismo pulmonar. Abundante contenido hipodenso en bronquios fuentes y bronquios de los lóbulos inferiores, puede corresponder a secreciones o a aspiración. Pequeña hernia hiatal. Ateromatosis aórtica.